TC de tórax

Hallazgos:
Examen técnicamente limitado por artefacto de movimiento respiratorio. Se logró una adecuada opacificación de la arteria pulmonar y sus ramas. No se observan defectos de llene en el árbol arterial pulmonar compatibles con trombos. Árbol traqueo-bronquial principal permeable. Enfisema paraseptal bilateral leve, sin cambios Opacidades en vidrio esmerilado parcheadas asociadas a focos de relleno alveolar que comprometen ambos lóbulos inferiores, lóbulo medio y língula principalmente en su aspecto central. Persiste nódulo calcificado sugerente de broncocele en el lóbulo inferior derecho, sin cambios. Derrame pleural bilateral leve, algo mayor a derecha, de densidad liquida, no tabicado, de menor cuantía que en examen previo. Calcificación pleural gruesa apical derecha, sin cambios. Corazón aumentado de tamaño a expensas de las cavidades auriculares. Calcificaciones gruesas en la válvula aortica y anillo mitral. No se observa derrame pericárdico. Tronco de la arteria pulmonar de calibre aumentado, mide 31. Aneurisma sacular del arco aórtico sin cambios. Extensas placas de ateroma calcificadas en la aorta torácica. Ateromatosis coronaria. No se observan linfonodos mediastínicos aumentados de tamaño. Pequeña hernia hiatal por deslizamiento

Impresión diagnóstica:
Examen sin evidencias de tromboembolismo pulmonar. Signos de edema pulmonar intersticial. Derrame pleural bilateral de mayor cuantía a derecha. Enfisema pulmonar leve, sin cambios Cardiomegalia a expensas de crecimiento biauricular. Signos de hipertensión pulmonar. Ateromatosis aórtica y coronaria. Aneurisma sacular del arco aórtico sin cambios.